TC de tórax

Hallazgos:
Extensa masa de aspecto neoplásico localizada en mediastino anterior, de realce heterogéneo y contornos lobulados, con algunas áreas de menor densidad en su espesor y que mide aproximadamente 14 x 11 x 14 cm en sus ejes axiales mayores y cefalocaudal respectivamente, En particular esta lesión engloba los grandes vasos mediastínicos, comprometiendo la aorta ascendente y su cayado, los vasos supraaórticos y el tronco de la arteria pulmonar, sin determinar amputación. También engloba y disminuye de calibre la vena cava superior y vena innominada. No se identifican calcificaciones en su espesor. Se asocia la presencia de conglomerados de adenopatías subcarinales e hiliares bilaterales de hasta 24 mm a derecha, adenopatías en cadenas mamarias internas, paracardíacas bilaterales de hasta 26 mm y algunas axilares y cervicales inferiores bilaterales de menor tamaño. Engrosamiento pleural bilateral, predominantemente en lóbulos superiores y mayor a derecha. Leve derrame pericárdico. Leve a moderado derrame pleural derecho y leve derrame izquierdo, de densidad líquida. Leve neumotórax basal anterior e intracisural, con tubo de drenaje pleural en tercio medio del hemitórax derecho en situación paracardíaca. Corazón de tamaño normal. Tráquea y bronquios principales permeables. El bronquio fuente derecho y algunas ramas segmentarias se encuentran englobadas por conglomerados de adenopatías, sin determinar oclusión. No se identifican imágenes de condensación. Nódulo pulmonar de 8 mm en segmento posterior del lóbulo superior derecho. Atelectasia casi total del lóbulo inferior derecho y subsegmentarias en lóbulos superior derecho, medio e inferior izquierdo. Esqueleto torácico sin lesiones de aspecto infiltrativo evidentes.

Impresión:
Extensa masa mediastínica de aspecto neoplásico, compatible con diagnóstico de referencia. Numerosas adenopatías mediastínicas, hiliares bilaterales, en cadenas mamarias internas, paracardíacas, cervicales inferiores y axilares bilaterales. Derrame pleural bilateralde mayor cuantía a izquierda donde es moderado. Se asocia engrosamiento pleural bilateral. Leve derrame pericárdico. Leve neumotórax derecho. Pequeño nódulo pulmonar derecho de naturaleza indeterminada.